TOMOGRAFÍA COMPUTADA DE TÓRAX
DESCRIPCIÓN DE HALLAZGOS: Vía aérea principal permeable. No se observa focos de condensación. Atelectasias bibasales. No se identifica nódulos pulmonares sospechosos. No se observa derrame pleural. Superficie pleural lisa. Grandes vasos del mediastino permeables y de calibre normal. Como variante anatómica, la arteria vertebral izquierda emerge del arco aórtico. Corazón de tamaño conservado. No se observa derrame pericárdico. Calcificaciones en arterias coronarias. Linfonodos mediastínicos de tamaño normal. Pequeña hernia hiatal por deslizamiento. Esqueleto torácico sin lesiones infiltrativas.
IMPRESIÓN DIAGNÓSTICA: Atelectasia bibasales. Ateromatosis coronaria. Pequeña hernia hiatal.